Antecedentes: Neoplasia de colon. Se cuenta con tomografías previas para comparar, la última del 28 de enero de 1017.
Descripción de hallazgos: Tráquea y bronquios permeables. Parénquima pulmonar sin focos de condensación. Persisten los nódulos pulmonares bilaterales, sin cambios al comparar con estudio previo, el mayor de ellos en el lóbulo inferior derecho de 17 mm. También persiste la imagen de partes blandas que rodea a un bronquio posterior basal derecho. No se observa derrame pleural. Aorta torácica, arteria pulmonar y corazón sin cambios. Vía venosa en vena cava superior. No se observan ganglios hiliares o mediastínicos mayores de 10 mm. Linfonodos cervicales inferiores y axilares normales. Estructura ósea sin lesiones destructivas o infiltrativas.
Impresión: Nódulos pulmonares sin cambios al comparar con estudio anterior.